Tomografía computada de tórax

Hallazgos:
Árbol traqueobronquial principal permeable. Bronquiectasias cilíndricas en el segmento superior del LID asociadas a bandas pleuroparenquimatosas retractiles, posiblemente residuales. Examen limitado parcialmente por hipoinsuflación, en este contexto se identifican algunas áreas de atenuación en mosaico, hallazgo que pudiera estar en contexto de fenómenos espiratorios. Parénquima pulmonar sin imágenes de condensación ni nódulos sospechosos. Nódulo calcificado en la língula, benigno (imagen 107). No se aprecia derrame pleural. Leve derrame pericárdico, alcanza un grosor de 10 mm. Corazón de tamaño normal. Extensas calcificaciones en vasos coronarios. Calcificaciones en el plano de la válvula aórtica y mitral. Grandes vasos mediastínicos de trayecto y calibre normales. En particular la aorta se observa de calibre y trayecto normal, con diámetro máximo aproximado de 36 mm en la porción ascendente. Algunas placas ateromatosas calcificadas en porción sinusal, en arco aórtico y aorta descendente. También se identifican placas calcificadas en origen de la arteria subclavia izquierda No se observa linfonodos mediastínicos aumentados de tamaño. No se aprecia lesiones óseas traumáticas ni destructivas evidentes.

Impresión:
Bronquiectasias cilíndricas el lóbulo inferior derecho. Ateromatosis aortocoronaria y de vasos supraaórticos. Calcificaciones en válvulas aórtica y mitral. Derrame pericárdico leve.